Hallazgos: Árbol traqueo bronquial principal permeable. Valoración del parénquima pulmonar limitada por escasa insuflación pulmonar, en estas condiciones no identifico áreas de condensación ni signos de compromiso intersticial, abundantes opacidades parenquimatosas en banda, en segmentos basales de lóbulos inferiores, de aspecto hipoventilatorio. No observo derrame pleural. Corazón de tamaño normal. Aorta y arteria pulmonar de calibre normal. Pericardio fino y sin derrame.